TC DE TÓRAX
Antecedentes clínicos de nódulos pulmonares en control. Se dispone de tomografía de febrero de 2017. Hallazgos. Tráquea y bronquios principal bifurcación de calibre normal, permeables. Persiste nódulo en segmento basal lateral del lóbulo inferior derecho de 3 mm, que no ha variado de tamaño respecto del control previo. Persiste nódulo sólido de 7 mm lateral del lóbulo inferior izquierdo, sin cambios. No se han agregado otras lesiones nodulares pulmonares ni áreas de condensación. No hay evidencias de derrame pleural. Corazón de tamaño. Calcificación en arterias coronarias en DA. Arteria pulmonar de calibre normal. Aorta de calibre y trayecto normales. No se han agregado adenopatías mediastínicas. Leve ascenso unión esofagogástrica. No se han agregado lesiones destructivas. Lesión puntiforme mamaria izquierda. Disminución difusa del coeficiente de atenuación hepática.
IMPRESIÓN: Nódulos pulmonares en lóbulos inferiores, estables. Calcificaciones coronarias. Esteatosis hepática difusa.